TC de tórax

Hallazgos:
La raíz aórtica es de morfología tricúspide, con moderada calcificación del anillo y leve calcificación de los velos. La aorta ascendente mide 34 mm y la descendente 28 mm, no se encontró dilataciones aneurismáticas. Mínima ectasia de la aorta a nivel del istmo. Troncos supraaórticos de origen convecional, presentando ateromatosis que estenosa levemente (aproximadamente 50%) el origen de la arteria subclavia izquierda. Arterias coronarias de origen habitual, permeables en las regiones proximales. Corazón de tamaño normal. Ateromatosis mixta de la aorta torácica caracterizada por placas de un espesor que va hasta los 6 mm, de superficie marcadamente irregular, lo que predomina en el tercio distal de la aorta descendente. Traquea y bronquios principales permeables. En el lóbulo inferior derecho se ve un nódulo de 8 mm en segmento basal posterior y otro de 6 mm en el basal lateral. Incidentalmente se ve un nódulo tiroideo izquierdo de 10 mm.

Impresión:
Signos de esclerosis valvular aórtica. Ateromatosis de la aorta torácica con placas de superficie irregular- ulcera de predominio en la aorta descendente distal. Estenosis leve de la subclavia izquierda. Nódulos pulmonares de aspecto indeterminado. Nódulo tiroideo izquierdo.